Informe de TC de tórax

Hallazgos:
Árbol tráqueo-bronquial principal permeable. Pulmones bien insuflados, sin sombras de condensación. De todos los nódulos que se controlan solo persiste uno en segmento apical del lobulo superior derecho y otro paracisural en el lobulo medio, ambos sin cambios. No se observa derrame pleural. Grandes vasos mediastínicos de trayecto y calibre normal. No se observa linfonodos mediastínicos aumentados de tamaño. Calcificaciones parietales del arco aortico. Corazón de tamaño normal. No se observa derrame pericardico.